Tomografía computada de tórax

Descripción de hallazgos:
Árbol traqueo bronquial principal permeable. Tubo traqueal bien posicionado. Múltiples focos de relleno alveolar en ambos campos pulmonares, predominando en língula y lóbulo inferior izquierdo, sin áreas evidentes de necrosis ni atenuación en “halo”. Derrame pleural bilateral de leve cuantía. No observo neumotórax. No observo linfonodos mayores de 10 mm mediastínicos. Arteria pulmonar de límite máximo de normalidad (3 cm de diámetro). Aorta torácica de calibre normal, con placas ateromatosas calcificadas en el arco y las arterias coronarias. Vía venosa central a derecha con extremo distal a nivel de vena cava superior. Sonda enteral por esófago torácico con extremo dirigido al abdomen. Imágenes de alta atenuación en la pared del esófago en su tercio distal compatibles con várices esofágicas. No observo neumotórax.

Impresión:
Compatible con neumonía multi focal, asociada a leve derrame bilateral. Várices esofágicas. Ateromatosis aorto coronaria.